TC de tórax

Descripción de hallazgos:
Vía aérea principal permeable. Opacidades en vidrio esmerilado parcheados bilaterales, asociado a engrosamiento septal interlobulillar difuso, algo mayor a derecha. Condensaciones lobulillares a derecha. Opacidades alveolares bibasales de aspecto atelectásico, similar a estudio previo. Derrame pleural bilateral moderado a derecha y leve a izquierda, sin cambios significativos. Corazón levemente aumentado de tamaño, en especial, la aurícula izquierda. Calcificaciones coronarias y de la válvula aórtica. Grandes vasos mediastínicos de calibre normal. Extensa calcificaciones parietales aórticas y de vasos supraaórticos. No se identifican adenopatías mediastínicas. La lesión quística de la pared torácica derecha permanece sin cambios. Aumento de densidad de partes blandas supraclavicular y axilar derechas, sin cambios. Lóbulo tiroideo derecho aumentado de tamaño, sin cambios.

Impresión:
Compatible con edema pulmonar intersticial y alveolar. Condensaciones lobulillares a derecha ¿neumonicas?